Informe de TC de tórax
Hallazgos: Vía aérea principal permeable. No se observa focos de condensación ni nódulos pulmonares mayores de 4 mm. Pequeño nódulo calcificado en el segmento superior del lóbulo inferior izquierdo, benigno. Tenue opacidades reticulares y en vidrio esmerilado periféricas bibasales, algo mayores a derecha, inespecíficas. Opacidad nodular de 4 mm subpleural basal derecha (imagen 105), de aspecto no agresivo. Grandes vasos mediastínicos permeables. Calcificaciones parietales aórticas y en troncos supraaórticos. Corazón de tamaño conservado. Linfonodos mediastínicos de hasta 10 mm en el eje menor en la región paratraqueal inferior izquierda. Linfonodos hiliares derechos calcificados. Pequeños nódulos hipodensos tiroideos. Esqueleto torácico sin lesiones destructivas. Gran masa sólida renal izquierda con realce heterogéneo, de aproximadamente 10 cm en su eje mayor en su porción valorable en este estudio. Los segmentos visibles de la vena renal izquierda se encuentran permeables.
Impresión: Masa sólida renal izquierda de aspecto neoplásico, concordante con diagnóstico de referencia. Sin evidencia de diseminación secundaria torácica. Ateromatosis aórtica y de troncos supraaórticos.